Hallazgos: Árbol traqueo bronquial principal permeable, con algunas secreciones en el lumen de la tráquea. Pulmones sin focos de condensación ni nódulos sospechosos. Tenues opacidades en vidrio esmerilado periféricas bibasales, que impresionan corresponder a fenómenos hipoventilatorios. No se observa derrame pleural ni neumotórax. Grandes vasos mediastínicos de trayecto y calibre conservados. Extensas placas de ateroma calcificadas aórticas, con compromiso del arco y la aorta ascendente. Corazón de tamaño conservado, con calcificaciones en arterias coronarias. Linfonodos mediastínicos de tamaño normal.
Impresión: Ateromatosis cálcica aórtica y de arterias coronarias.